TOMOGRAFÍA COMPUTADA DE TÓRAX

HALLAZGOS:
Examen limitado por artefacto de movimiento. Árbol tráqueo-bronquial principal permeable. Grandes vasos mediastínicos de trayecto y calibre normal. Extenso foco de condensación comprometiendo segmentos apical y posterior del LSD, presenta áreas de menor densidad con engrosamiento de los septos interlobulillares y atenuación en vidrio esmerilado, con patrón en empedrado. Genera abombamiento de la cisura mayor. Además se observan opacidades nodulares mal definidas y áreas con atenuación en vidrio esmerilado predominantemente en segmentos basales de LID. No se observa derrame pleural. No se observa linfonodos mediastínicos aumentados de tamaño. Corazón de tamaño normal. Incidentalmente se observa vesícula biliar escleroatrófica.

IMPRESIÓN:
Extenso foco de condensación en LSD compatible con proceso neumónico en evolución. Los nódulos en vidrio esmerilado descritos también impresionan en el contexto de cuadro infeccioso. Vesícula biliar escleroatrófica